Tomografía computada de tórax

Descripción de hallazgos:
Árbol traqueo-bronquial principal permeable. Pulmones sin imágenes de condensación. Nódulos pulmonares sólidos bilaterales, uno en LID segmento apical en la cisura oblicua de 4mm (imagen 136), sin cambios respecto a estudio previo. Nódulo totalmente calcificado de 3mm en LSI segmento lingular (imagen 136), benigno. No se observa derrame pleural ni nódulos pleurales. No se observa derrame pericárdico. Corazón de tamaño normal. Calcificaciones coronarias. Grandes vasos mediastínicos de trayecto y calibre normales. Escasas placas ateromatosas calcificadas en la aorta descendente. No se observa linfonodos mediastínicos aumentados de tamaño. Fractura con acuñamiento anterior del 8º cuerpo vertebral dorsal. Nódulos tiroideos bilaterales, a izquierda hipodenso, mide 30 mm y ha aumentado de tamaño, comprime la vena yugular interna izquierda, la que se encuentra permeable.

Impresión:
Nódulo pulmonar derecho de naturaleza indeterminada, sin cambios respecto a control previo. Ateromatosis aortocoronaria. Fractura vertebral dorsal. Nódulos tiroideos, el izquierdo de mayor tamaño.